TC de tórax
Descripción de hallazgos: Árbol traqueo-bronquial principal permeable. No se observan focos de condensación ni nódulos de aspecto sospechoso. Superficies pleurales y pericardio sin alteraciones. Grandes vasos mediastínicos de trayecto y calibre normal. Ateromatosis aórtica, coronaria y de vasos supraaórticos. Corazón de tamaño normal. No observo linfonodos aumentados de tamaño. Várices esofágicas. No se observan lesiones óseas de aspecto agresivo.
Impresión diagnóstica: Estudio sin evidencia de diseminación torácica de primario conocido.